Tomografía computada de tórax
Descripción de hallazgos: Árbol traqueo-bronquial principal permeable. Pulmones adecuadamente insuflados, sin imágenes de condensación. En el segmento basal posterior izquierdo se observan opacidades lineales, engrosamiento bronquial, tenue aumento de densidad y numerosos nódulos centrolobulillares. En el segmento basal posterior del LID se identifican también algunos nódulos centrolobulillares en menor cuantía. Nódulo sólido de 12 mm (previamente 10 mm), redondeado, de bordes bien definidos y homogéneo, ubicado en el segmento basal lateral del LID, que contacta con la superficie pleural, sin signos de infiltración de la pared. Pequeños nódulos calcificados aislados menores de 3 mm, benignos. Banda atelectásica lingular. Superficies pleurales y pericardio sin alteraciones. Corazón de tamaño normal. Grandes vasos mediastínicos de trayecto y calibre normales. No se observan linfonodos mediastínicos aumentados de tamaño. Cambios degenerativos de la columna dorsal, sin lesiones óseas destructivas. Reservorio de quimioterapia en plano subcutáneo de la región pectoral derecha, con extremo distal del catéter en vena cava superior.
Impresión: Nódulo sólido en el LID, de leve mayor tamaño respecto a examen previo. Pequeños nódulos centrolobulillares basales bilaterales mayor izquierda, que impresiona en el contexto de un compromiso infeccioso de la vía aérea distal.